Descripción de hallazgos: Árbol traqueo-bronquial principal permeable. Pulmones sin imágenes de condensación ni nódulos sospechosos. Atelectasia subsegmentaria en lóbulo medio. Superficies pleurales y pericardio sin alteraciones. Corazón de tamaño normal. Grandes vasos mediastínicos de trayecto y calibre normales. No se observa linfonodos mediastínicos aumentados de tamaño. Linfonodos hiliares de hasta 5 mm. Elementos de osteosíntesis en húmero izquierdo. Acuñamiento de los cuerpos vertebrales de T8, T12 y L1. Fracturas antiguas costales bilaterales.
Impresión: Acuñamientos vertebrales dorsales y lumbares y fracturas costales antiguas bilaterales.